DESCRIPCIÓN DE HALLAZGOS:
Tráquea y bronquios permeables, de calibre conservado. Escasas imágenes de enfisema. No se observan focos de condensación o nódulos sospechosos. Opacidades lineales de aspecto atelectásico basal bilateral. No se observa derrame pleural. Grandes vasos del mediastino de trayecto y calibre conservado. Arteriosclerosis aórtica y de arterias coronarias. Corazón con prominencia de las cavidades izquierdas. Leve cantidad de líquido pericárdico. Linfonodos hiliares y mediastínicos de tamaño normal. No se identifica lesiones óseas destructivas.

IMPRESIÓN DIAGNÓSTICA:
Examen sin hallazgos sugerentes de hemorragia alveolar. Atelectasias basales subsegmentarias bilaterales. Cardiomegalia. Arteriosclerosis aórtica y coronaria.